TOMOGRAFÍA COMPUTADA DE TÓRAX
HALLAZGOS: Árbol tráqueo-bronquial principal permeable. Opacidades en vidrio esmerilado bilaterales, parcheadas, de predominio periférico y basal, con bandas parenquimatosas subpleurales y atelectasias subsegmentaria bibasales. No se observan nódulos sospechosos. Superficies pleurales y pericardio sin alteraciones. No se observa derrame pleural. Corazón de tamaño normal. Grandes vasos mediastínicos de trayecto y calibre normales. Leve ateromatosis del arco aórtico de los vasos supraaórticos. No se observan linfonodos mediastínicos ni hiliares aumentados de tamaño. No se identifican lesiones traumáticas ni destructivas en el esqueleto torácico. Hígado de forma y tamaño normales, con diminución difusa de su densidad y una hipodensa de aspecto quístico, de 98 x 87 mm, que impresiona de mayor tamaño que en estudio del 23-08-1018.
IMPRESIÓN: Hallazgos altamente sugerentes de neumonía por COVID-19. Leve ateromatosis aórtica. Esteatosis hepática difusa. Lesión quística hepática de mayor tamaño que en estudio previo.